Tomografía computada de tórax
Hallazgos: Engrosamiento parietal concéntrico, hipercaptante y discontinuo que compromete el arco aórtico y aorta torácica descendente distal y se extiende al ostium de los vasos supra-aórticos, siendo más evidente en el tronco braquiocefálico y en la arteria subclavia izquierda. Se asocia discreto aumento de atenuación del tejido adiposo periaórtico. El grosor máximo de los segmentos torácicos comprometidos no supera los 6 mm. También se aprecia similar compromiso en aorta abdominal hasta el origen de ambas arterias renales, el cual no ha variado significativamente respecto al estudio previo. Leve estenosis estimada como menor al 50% en el tercio proximal del tronco celíaco. Tronco de la arteria pulmonar de 22 mm de diámetro. Leve dilatación fusiforme del tronco izquierdo de la arteria pulmonar a nivel de su bifurcación. No se identifican defectos de llene en el árbol arterial pulmonar compatibles con trombos en este estudio no dirigido. Cámaras cardiacas de tamaño conservado, con relación VD/VI < 1. No se observan linfonodos mediastínicos aumentados de tamaño. Superficies pleurales y pericardio sin alteraciones. Árbol traqueo-bronquial principal permeable. No se identifican imágenes de condensación ni nódulos sospechosos. Pequeñas bandas atelectásicas bibasales. Esqueleto torácico sin lesiones traumáticas ni infiltrativas evidentes. Pequeño nódulo tiroideo derecho de 5 mm. Lesión nodular de 5 mm en línea media del plano dermo-epidérmico de la región torácica.
Impresión: Compromiso inflamatorio de grandes vasos, que involucra la aorta tóraco-abdominal, los troncos supraaórticos y algunas ramas viscerales abdominales. Considerar vasculitis de grandes vasos.